Hallazgos: Aorta torácica de calibre y trayecto conservados en todos sus segmentos, con múltiples placas ateromatosas, algunas calcificadas. No se observa flap de disección, hematomas intramurales ni úlceras penetrantes. Tronco de la arteria pulmonar de 24 mm de diámetro. Corazón de tamaño normal. Linfonodos mediastínicos de tamaño normal. En la pleura superior derecha, por su aspecto anterior, se identifica una lesión nodular lisa de bordes convexos, de densidad adiposa, sin realce con el contraste. Pericardio sin alteraciones. Vía aérea central permeable. No se observan focos de condensación. Opacidades subpleurales reticulares en áreas de declive, posiblemente hipoventilatorias. Granuloma calcificado de 5 mm en el lóbulo medio. Leve enfisema pulmonar. Pulmones adecuadamente insuflados, sin imágenes de condensación ni nódulos. Esqueleto torácico sin lesiones destructivas. Hemangiomas en los cuerpos vertebrales de T7 y T12. En el origen de la arteria carótida común izquierda, se observa una placa ateromatosa calcificada, que determina una obstrucción luminal total, con ausencia de flujo hacia distal.
Impresión diagnóstica: Examen sin evidencias de disección aórtica, hematoma intramural ni úlcera penetrante. Leve enfisema pulmonar. Severa enfermedad ateromatosa aórtica. Lipoma pleural derecho. Estenosis completa de la arteria carótida común izquierda, con ausencia de flujo hacia distal.